INFORME DE TC DE TÓRAX
HALLAZGOS: Arbol traqueobronquial principal permeable. Múltiples focos bilaterales de relleno alveolar, el de mayor tamaño compromete gran parte del lóbulo superior derecho, predominando en los segmentos apical y posterior, se observa otros focos de menor tamaño, nodulares a nivel del lóbulo medio, en la periferia del segmento basal lateral del lóbulo inferior derecho y basal medial del lóbulo inferior izquierdo, hay otros pequeños focos peribronquiales en el segmento anterior del lóbulo superior izquierdo y ápico-posterior de este mismo lóbulo. Derrame pleural derecho de leve cuantía. A nivel del mediastino se observa adenopatías en ubicación paratraqueal inferior, de hasta 29 mm. Corazón de tamaño normal. Derrame pericárdico laminar. Aorta torácica de calibre normal, al igual que la arteria pulmonar. Finas calcificaciones parietales aórticas. Vía venosa supraclavia izquierda con extremo distal en vena cava superior. Moderada dilatación del esófago torácico. Por detrás de los pilares diafragmáticos a nivel paraespinal bilateral se observa un aumento de volumen con densidad cercana al agua, miden 20 mm a cada lado. En los cortes que incluyen abdomen se advierte un par de imágenes nodulares hipodensas en el hígado, inferiores a 10 mm., pueden corresponder a quistes.
IMPRESIÓN: Los hallazgos a nivel pulmonar son compatibles con neumonia multifocal, no se observa cavitación actual. Derrame pleural derecho de leve cuantía. Dilatación del esófago torácico. Las imágenes descritas a nivel paraespinal plantean dilatación de vainas radiculares espinales.